Tomografía computada de tórax

Hallazgos:
Adecuado contraste de la arteria pulmonar y sus ramas, no se observaron defectos de llenado que sugieran trombos. Tronco arterial pulmonar dilatado, mide 32 mm. Corazón de tamaño conservado, leve derrame pericárdico. No se observa adenopatías ni derrame pleural. Aorta torácica permeable de calibre normal. Vía aérea principal permeable. Dilatación bronquial cilíndrica bilateral leve. No se observa focos de condensación ni nódulos de carácter sospechoso. Nódulo calcificado lingular, benigno. Han aparecido imágenes en banda y en vidrio esmerilado parcheadas en ambos campos pulmonares, de predominio periférico en las regiones medio - superiores. Sin lesiones óseas de carácter agresivo. Fracturas costales bilaterales con signos de consolidación en evolución.

Impresión:
Sin evidencias de tromboembolismo pulmonar. Dilatación de la arteria pulmonar. Aparición de focos de vidrio esmerilado parcheados bilaterales, que pueden ser de origen inflamatorio. Considerar covid 19. Leve derrame pericárdico. Escasas bronquiectasias bilaterales.